Hallazgos:
TVP en estudio. Vía aérea principal permeable. Leve engrosamiento bronquial en el lóbulo inferior derecho, con impactación mucosa distal. Pequeños nódulos mal definidos de distribución centrolobulillar en vidrio esmerilado en el segmento basal anterior del lóbulo inferior derecho. No se observa nódulos sospechosos ni focos de condensación. Bandas atelectásicas en el lóbulo superior derecho. No se observa derrame pleural. Glándula tiroides aumentada tamaño, con nódulos pequeños hipodensos bilaterales. Grandes vasos mediastínicos permeables y calibre normal. Placas de ateroma no calcificadas parietales en aorta ascendente. Corazón de tamaño normal, no se observa derrame pericárdico. No se identificaron adenopatías según criterio de tamaño. Sin lesiones óseas de carácter agresivo.

Impresión:
Focos de vidrio esmerilado del lóbulo inferior derecho de aspecto inflamatorio. Ateromatosis aórtica. Bocio nodular.